TOMOGRAFÍA COMPUTADA DE TÓRAX
HALLAZGOS: Examen subóptimo, con falta de opacificación de las ramas distales. No se observan defectos de llene en el árbol arterial pulmonar compatibles con trombos. Tronco de la arteria pulmonar de 28 mm de diámetro. Cámaras cardiacas de tamaño conservado, con relación VD/VI < 1. Mínimo derrame pericárdico. Grandes vasos mediastínicos sin alteraciones. No se observan linfonodos mediastínicos aumentados de tamaño. Árbol traqueo-bronquial principal permeable. Atelectasia - Condensación de los segmentos basales de ambos lóbulos inferiores y en la língula asociado a broncograma aéreo, de leve mayor magnitud respecto a estudio previo. No se observa derrame pleural. Cambios degenerativos de columna dorsal.
IMPRESIÓN: Examen sin evidencias de tromboembolismo pulmonar. Condensaciones atelectásicas bilaterales.